TC de tórax

Hallazgos:
Tubo traqueal a 2 cm de la carina. Tráquea y bronquios permeables y de calibre. En el hemitórax izquierdo se observa leve derrame pleural asociado a condensación y disminución de volumen del lóbulo inferior. No se observan nódulos pulmonares. Grandes vasos de configuración y calibre conservado. Corazón de tamaño normal. Vía venosa insinuada en aurícula derecha.

Impresión:
Derrame pleural izquierdo asociado a disminución de volumen y condensación en el lóbulo inferior.